Informe de TC de tórax

Descripción de hallazgos:
Árbol tráqueo bronquial principal permeable. En el segmento superior del lóbulo inferior derecho se observa un nódulo sólido de 19 mm, de contornos microlobulados, con algunos nódulos satélite de hasta 5 mm. Se identifican dos nódulos de 5 mm en los segmentos superior del LII (imagen 69) y en el segmento lateral del LM (imagen 111). Otros pequeños nódulos menores de 4 mm bilaterales. No se observa imágenes de condensación. Superficies pleurales y pericardio sin alteraciones. Corazón de tamaño normal. Grandes vasos mediastínicos de calibre y trayecto normales. Ateromatosis cálcica aórtica. Linfonodos hiliares derechos aumentados de tamaño, hasta 21 mm. No se observa adenopatías mediastínicas. Tiroides aumentada de tamaño a expensas del lóbulo derecho, con un lóbulo heterogéneo de 28 mm. Esqueleto torácico sin lesiones infiltrativas evidentes.

Impresión:
Nódulo sólido en el lóbulo inferior derecho de aspecto neoplásico, asociado a adenopatías hiliares ipsilaterales. Pequeños nódulos pulmonares bilaterales de naturaleza indeterminada. Nódulo tiroideo derecho. Ateromatosis aórtica.